Tomografía computada de tórax

Hallazgos:
La adenopatía supraclavicular derecha tiene un diámetro menor de 2,3 cm (en estudio previo correspondía a 2,9 cm). La adenopatía prevascular adyacente al arco aórtico tiene un diámetro corto de 20 mm (en estudio previo 25 mm). Persiste engrosamiento de partes blandas en torno al bronquio derecho, y la opacidad pulmonar aplanada del segmento anterior del lóbulo superior derecho que debe corresponder a la lesión primaria. Sin variación significativa. Se han hecho evidentes opacidades pulmonares mal delimitadas, en vidrio esmerilado y focos de condensación comprometiendo el segmento superior del lóbulo inferior derecho y lóbulo superior derecho, pueden corresponder a focos neumónicos. No observo aparición de otras lesiones pulmonares. Aorta y arteria pulmonar de calibre normal. Corazón de tamaño normal. Aumento de tamaño de la tiroides.

Impresión:
Control de neoplasia pulmonar avanzada, con diseminación nodal mediastínica y supraclavicular derecha, las que han disminuido de tamaño respecto a control precedente. Focos posiblemente inflamatorios en LID y LSD. INFORME PACIENTE PROTOCOLO SEGÚN RECIST LESIONES TARGET Nº Órgano Subsitio Medidas (mm) 1 supraclavicular derecha 23 2 mediastino prevascular 20 Sumatoria Total 43 LESIONES NO TARGET Nº Órgano Subsitio 1 hilio derecho peribronquial Presente Ä 2 LSD anterior Presente Ä LESIONES NUEVAS No